Tomografía computada de tórax
Hallazgos: Examen parcialmente limitado por artefacto movimiento, con buena opacificación de la arteria pulmonar y sus ramas. Defectos de llene de la rama lobar del lóbulo medio con extensión a ramas segmentarias mediales y laterals y de ramas segmentarias del segmento basal medial derecho, compatible con tromboembolismo pulmonar agudo. Tronco de la arteria pulmonar de 26 mm de diámetro. Resto de los grandes vasos mediastínicos de trayecto calibre normal, con leve ateromatosis aórtica calcificada. Cámaras cardiacas de tamaño conservado, con relación VD/VI < 1. Escasas calcificaciones de la válvula aórtica. Las adenopatías mediastínicas e hiliares derechas persisten de similar tamaño, esta última de hasta 15 mm. Similar extensión del vidrio esmerilado con patrón en empedrado, se han agregado algunos focos de condensación en lóbulo superior izquierdo y han disminuido los focos de condensación de ambos lóbulos inferiores. No ha aparecido derrame pleural ni neumotórax. Vía aérea central permeable con dilataciones bronquiales en ambos lóbulos inferiores y en lóbulo superior izquierdo. Hernia hiatal.
Impresión: Tromboembolismo pulmonar agudo de rama lobar media y segmentarias del lóbulo medio y segmento basal medial derecho, sin signos de sobrecarga de cavidades derechas. Neumonía multifocal de similar extensión que en estudio previo. Adenopatías mediastínicas e hiliar derecha sin variaciones.